Descripción de hallazgos:
Examen técnicamente adecuado, con buena opacificación de la arteria pulmonar y sus ramas. No se observan defectos de llene en las ramas de la arteria pulmonar compatibles con trombos. Tronco de la arteria pulmonar de 29mm de diámetro. Corazón de tamaño conservado, con relación VD/VI < 1. Leve cantidad de líquido pericárdico. Grandes vasos mediastínicos sin alteraciones. Linfonodos mediastínicos y paraesofágicos aumentados de tamaño, de hasta 19 mm a nivel subcarinal. Gran derrame pleural derecho asociado aumento de la captación del medio de contraste en la pleura parietal. Determina severo efecto de masa caracterizado por atelectasia completa del pulmón derecho y en desviación del mediastino hacia contralateral. No se observa derrame pleural izquierdo ni neumotórax. Tráquea y bronquios principales permeables. Artefacto de movimiento que limitada la evaluación del parénquima pulmonar. No se observa imagen de condensación en el campo pulmonar izquierdo. Nódulo de 5 mm (imagen 26) en el segmento ápico posterior. Atelectasias subsegmentarias a izquierda, de predominio basal. No se observan lesiones traumáticas recientes ni destructivas evidentes. Hígado de contorno nodular y aumento de tamaño relativo del lóbulo izquierdo. También se observa líquido peritoneal, linfonodos infradiafragmáticos aumentados de tamaño y colelitiasis.

Impresión diagnóstica:
Examen sin evidencia de tromboembolismo pulmonar. Severo derrame pleural derecho que determina atelectasia completa del pulmón derecho y desplazamiento del mediastino. Considerar etiología neoplásica como primera posibilidad. Adenopatías mediastínicas, paraesofágicas infradiafragmáticas.